TC DE TÓRAX

DESCRIPCIÓN DE HALLAZGOS:
Árbol traqueo bronquial principal permeable. Pulmones sin imágenes de condensación. Pequeños nódulos sólidos en el segmento posterior del LSD de 2 y 3 mm (imagen 117), con el de mayor tamaño que podría corresponder a un pequeño foco de impactación mucosa. Pequeño nódulo calcificado en lóbulo inferior derecho (imagen 173). Superficies pleurales y pericardio sin alteraciones. Corazón de tamaño normal. Masa inter cavo aórtica proximal (imagen 291), que contacta el pilar diafragmático derecho y la pared posterior de la vena cava, desplazándola hacia anterior. Resto de los grandes vasos mediastínicos sin alteraciones evidentes en este estudio sin contraste. No se observan linfonodos mediastínicos ni axilares aumentados de tamaño. No se identifica lesiones óseas traumáticas ni destructivas evidente. Cambios degenerativos en la columna dorsolumbar. Nódulo tiroideo derecho de 13 mm.

IMPRESIÓN:
Masa intercavo-aórtica con el aspecto de metástasis de neoplasia renal. Pequeño nódulo sólido en el segmento posterior del LSD, de carácter indeterminado. Nódulo tiroideo derecho.